Informe de TC de tórax

Hallazgos:
Tráquea y bronquios principales permeables y de calibre normal. El tubo traqueal se encuentra en la carina, insinuado hacia el bronquio fuente derecho. No se observan signos de enfisema o hemorragia mediastínica. Grandes vasos de configuración y calibre normal. Corazón de tamaño conservado. No se observa derrame pericárdico. Sonda enteral avanzada hacia el abdomen. Condensación y disminución de volumen de ambos lóbulos inferiores y del segmento superior del lóbulo superior izquierdo. Leve derrame pleural bilateral. Tubo de drenaje pleural izquierdo ingresando en la región basal con extremo ubicado a la altura de la aorta descendente. Leve neumotórax izquierdo. No se observan signos de lesión ósea traumática.

Impresión diagnóstica:
Tubo traqueal muy cercano a la carina. Condensación de ambos lóbulos inferiores y lóbulo superior izquierdo. Leve derrame pleural bilateral. Leve neumotórax izquierdo.